Tomografía computada de tórax

Descripción de hallazgos:
Tubo traqueal bien posicionado. Disminución de calibre de la tráquea y bronquios principales por adquisición en espiración. La valoración del parénquima pulmonar está limitada por artefacto de movimiento respiratorio, en estas condiciones se reconoce escasas opacidades en vidrio esmerilado en lóbulos superiores, y algunas atelectasias subsegmentarias de predominio basal bilateral. Aorta torácica presenta este pasiva del segmento ascendente que alcanza 43 mm, placas de ateroma parcialmente calcificada del arco y segmento descendente. Corazón aumentado globalmente de tamaño. No hay adenopatías hiliares o mediastínicas. Sonda por esófago torácico con extremo distal dirigido hacia abdomen. Tiroides difusamente aumentada tamaño, con un nódulo del lóbulo derecho. Mínimo derrame pleural bilateral.

Impresión:
Ateromatosis de la aorta torácica. Mínimo derrame pleural. Tenues focos en vidrio esmerilado, posiblemente de naturaleza inflamatoria - Infecciosa. Atelectasias basales.